TC DE TÓRAX
HALLAZGOS: Examen limitado por artefacto de movimiento. Adecuada opacificación de arteria pulmonar hasta sus ramas secundarias sin identificar defectos endoluminales compatibles con trombos. Tronco de la arteria pulmonar de calibre normal, mide 24 mm de Diámetro. Traquea y bronquios principales permeables. Campos pulmonares bien expandidos. No hay condensaciones. No se observa derrame pleural. Aumento de tamaño de cavidades cardiacas.. No hay derrame pericardio . Aorta torácica de calibre conservado, con ateromatosis a nivel del cayado. No se observan adenopatías hiliares o mediastínicas.
IMPRESIÓN DIAGNÓSTICA: Examen negativo para Tromboembolismo pulmonar.